Tomografía computada de tórax
Antecedentes clínicos: Examen preoperatorio de reemplazo valvular aórtico.
Hallazgos: Tráquea y bronquios permeables.Parénquima pulmonar sin focos de condensación ni nódulos sospechosos. No se observa derrame pleural. Aorta torácica de trayecto y calibre conservado. Calcificaciones en la porción tubular adyacente a la raíz aórtica, hacia superior se observan escasas calcificaciones. Calcificaciones en el cayado y algunas placas en la aorta descendente. Calcificaciones en arterias coronarias. Arteria pulmonar de calibre conservado. Corazón aumentado tamaño extensa de las cavidades izquierdas. Válvula aórtica protésica. La distancia entre el VD y el esternón es de 17 mm No se observan adenopatías hiliares o mediastínicas. Pequeño nódulo paratraqueal superior izquierdo, con aspecto de un nódulo tiroideo de 20 mm Suturas metálicas esternales. El manubrio esternal tiene signos de no unión y la sutura del cuerpo esternal está consolidada. Quistes renales.
Impresión: Aterosclerosis aórtica y coronaria. Válvula aórtica protésica. Cardiomegalia.